TC de tórax

Hallazgos:
El tronco de la arteria pulmonar es de calibre normal. En este control no se observan defectos de llene sugerentes de tromboembolismo. La relación ventrículo derecho-ventrículo izquierdo es menor a 1. Aorta torácica de calibre normal. Adenopatias paratraqueales inferiores. Han aumentado de tamaño con respecto a examen previo. Las mayores miden hasta 18 mm en el eje menor. No se observa derrame pleural ni pericárdico. Tráquea y bronquios principales permeables. En el parénquima pulmonar se observa múltiples quistes de hasta 37 mm, aumentando de tamaño al comparar con examen previo, de paredes finas, difusamente distribuidas en ambos campos, más numerosos en los lóbulos inferiores. Se asocian a vidrio esmerilado, reticulo intralobulillar y bronquiolectasias por tracción lo que indica desarrollo de fibrosis.

Impresión:
Examen sin evidencias de tromboembolismo. Enfermedad quística pulmonar asociado a signos de enfermedad pulmonar intersticial con fibrosis ¿neumonía linfocítica intersticial? Adenopatías mediastínicas.